TC de tórax

Descripción de hallazgos:
Árbol traqueo-bronquial principal permeable. Tenues opacidades parcheadas en vidrio esmerilado bilaterales, de predominio apical, particularmente en el ápice derecho. No se observa focos de condensación. Pequeños nódulos pulmonares sólidos bilaterales, el mayor de 4 mm en segmento lateral del lóbulo medio. Corazón de tamaño normal. No se observa derrame pericárdico. Grandes vasos mediastínicos son de trayecto y calibre normales. No se observan linfonodos mediastínicos aumentados de tamaño. No se observa derrame pleural. Esqueleto torácico sin evidencias de lesión ósea destructiva.

Impresión:
Tenues opacidades en vidrio esmerilado pulmonares bilaterales, que pudieran corresponder a etiología inflamatoria-infecciosa. Considerar germen oportunista. Pequeños nódulos pulmonares de aspecto indeterminado.